HALLAZGOS:
Árbol traqueo-bronquial principal permeable. No se observa focos de condensación ni nódulos sospechosos. Pequeños cambios fibróticos focales mediales en el lóbulo inferior derecho, adyacentes a osteofitos dorsales. Banda atelectásica en el lóbulo medio. No se observa derrame pleural. Corazón de tamaño normal. Pericardio sin alteraciones. Grandes vasos mediastínicos de trayecto y calibre conservados. No se observa adenopatías mediastínicas. Esqueleto torácico sin lesiones destructivas. Cambios degenerativos dorsales. No se visualiza la glándula tiroides.

IMPRESIÓN:
Examen sin hallazgos de significado patológico.